TC de tórax

Antecedentes clínicos:
Infección del tracto urinario complicado. Obs absceso.

Descripción de hallazgos:
Tráquea y bronquios permeables. Engrosamiento de septos interlobulillares, mayor en las regiones superiores que sugiere algún grado de edema. No se observan focos de condensación. Bandas atelectásicas basales bilaterales. No se identifican nódulos sospechosos. Leve derrame pleural bilateral sin signos de loculación. Vía venosa en aurícula derecha. Aorta torácica trayecto y calibre conservado. Leve aumento calibre del tronco de la arteria pulmonar, mide 30 mm. La relación arteria pulmonar aorta es mayor de 1. Corazón de tamaño dentro límites normales. Linfonodos mediastínicos prominentes, de hasta 10 mm. Hernia hiatal por deslizamiento. Nódulo tiroideo izquierdo de 9 mm. Estructura ósea sin lesiones.

Impresión:
Algunos signos sugerentes de edema intersticial. Aumento de calibre de la arteria pulmonar. Derrame pleural bilateral.